TC DE TÓRAX

HALLAZGOS:
Árbol traqueo-bronquial principal permeable. Secreciones en bronquio fuente de derecho. Extensos focos de vidrio esmerilado difuso, asociado a condensaciones nodulares de distribución peribroncovascular, en ambos campos pulmonares. Engrosamiento septal en regiones medias e inferiores de ambos pulmones, algunos con apariencia de empedrado. Superficies pleurales y pericardio sin alteraciones. Corazón de tamaño normal. Al menos tres stent en arterias coronarias. Grandes vasos mediastínicos de trayecto y calibre normales. Calcificaciones parietales de troncos supraaórticos. No se observan linfonodos mediastínicos aumentados de tamaño. Esqueleto torácico sin lesiones. Espondilosis dorsal.

IMPRESIÓN:
Vidrio esmerilado difusos y focos de condensación bilaterales, patrón atìpico para neumonía por COVID 19. Leve ateromatosis de troncos supraaórticos.